Descripción de hallazgos: Marcado ascenso del hemidiafragma izquierdo, sin observarse defectos sugerentes de hernia diafragmática. Bandas atelectásicas en la base pulmonar izquierda, secundarias al ascenso diafragmático. Árbol tráqueo-bronquial permeable. Grandes vasos mediastínicos de trayecto y calibre normal. No se observa derrame pleural. No se observa linfonodos mediastínicos aumentados de tamaño. Corazón de tamaño normal. No se observan lesiones del esqueleto torácico.
Impresión: Ascenso diafragmático izquierdo. No se observa imagen sugerente de hernia.